INFORME DE TC DE TÓRAX

HALLAZGOS:
Vía aérea principal permeable. No se observa focos de condensación ni nódulos pulmonares de carácter sospechoso, tampoco derrame pleural. No se visualiza el lóbulo tiroideo izquierdo. Grandes vasos mediastínicos permeables y de calibre normal. Corazón de tamaño normal, no se observa derrame pericárdico. Linfonodos de tamaño normal. No se observa lesiones focales en la regiones supraclaviculares. Sin lesiones óseas de carácter agresivo.

IMPRESIÓN:
Sin hallazgos de significado patológico.